TOMOGRAFÍA COMPUTADA DE TÓRAX
HALLAZGOS: Se compara con Tac previo del 11 enero del 2011. Se observa resolución del foco de condensación que comprometía el lóbulo inferior derecho, persistiendo sólo una banda atelectásica en el segmento basal medial de este lóbulo, con impactación mucosa de algunos bronquios subsegmentarios a este nivel. En el segmento posterior del lóbulo superior derecho, inmediatamente adyacente a la pared posterior del bronquio fuente derecho y vena ácigos, ha aparecido una imagen nodular de 18 mm de diámetro, que presenta realce periférico y centro hipodenso posterior al uso de medio de contraste. Esta imagen no es visible en las imágenes que disponemos del examen previo Lesiones fibro retráctiles en ambos lóbulos superiores. Bronquiectasias por tracción en el lóbulo medio y en el segmento lingular inferior y discreto aumento de grosor de las partes bronquiales, particularmente en el lóbulo inferior derecho. Enfisema centro lobulillar y para septal comprometiendo predominantemente los lóbulos superiores. Placas ateromatosas calcificadas en las paredes aórticas. Numerosos linfonodos hiliares y mediastínicos, sin cambios significativos con respecto a examen previos, la mayor de ellas de aproximadamente 18 mm de diámetro en el hilio derecho. Cámaras cardiacas de tamaño normal.
IMPRESIÓN: Resolución del foco de condensación del lóbulo inferior derecho, compatible con neumonía. Aparición de una lesión nodular con centro hipodenso en el segmento posterior del lóbulo superior derecho. Por su reciente aparición y el realce periférico con centro hipodenso, posiblemente corresponde a una lesión inflamatoria/ infecciosa. Enfisema pulmonar.